HALLAZGOS:
Tráquea y bronquios principales permeables. Bronquiectasias cilindricas en lóbulo medio y ambos lóbulos superiores (incluido el segmento lingular), con impactación mucosa de bronquios subsegmentarios. En el segmento lateral del lóbulo medio se observa además un grupo de densidades centrolobulillares compatibles con un foco de bronquiolitis infecciosa. Banda atelectásica en el segmento lingular inferior. Grandes vasos mediastínicos de trayecto y calibre normal. Escasas placas calcificadas en las paredes aórticas. No se observa derrame pleural. No se observa linfonodos mediastínicos aumentados de tamaño. Corazón de tamaño normal.

IMPRESIÓN DIAGNÓSTICA:
Enfermedad de la via aérea caracterizada por bronquiectasias cilíndricas e impactación mucosa en las localizaciones descritas y foco de densidades centrolobulillares compatible con bronquiolitis infecciosa en el lóbulo medio.